Hallazgos: Árbol tráqueo-bronquial principal permeable. Grandes vasos mediastínicos de trayecto y calibre normal. No se observan flap de disección ni trombos. La aorta torácica 20 mm a nivel valvular, 32 mm a nivel sino-tubular y 25 mm a nivel proximal. La aorta descendente mide 22 mm. Pulmones insuflados, sin imágenes de condensación ni nódulos. Bandas atelectásicas subsegmentatias bibasales bilaterales No se observa derrame pleural. No se observa linfonodos mediastínicos aumentados de tamaño. Corazón de tamaño normal. No se observa derrame pericárdico.
Impresión: Examen sin evidencias de disección aórtica.